TC DE TÓRAX

DESCRIPCIÓN DE HALLAZGOS:
Arbol traqueo-bronquial principal permeable, con traqueocele de 10 mm. No se observan focos de condensación ni nódulos aspecto sospechoso mayores a 4 mm. Adherencias pleuropulmonares basales izquierdas, sin engrosamiento pleural ni imágenes nodulares en su interior, inespecíficas. No se observa derrame pleural. Corazón de tamaño conservado. Pericardio sin alteraciones. Grandes vasos mediastínicos de aspecto y calibre conservado. No se observan linfonodos mediastínicos aumentados de tamaño. No se identifica lesiones óseas traumáticas ni destructivas en el esqueleto torácico. Colelitiasis. Probable páncreas divisum, de parcial caracterización en este estudio no dirigido. Quistes renales de aspecto simple a izquierda.

IMPRESIÓN:
Adherencias pleuropulmonares basales izquierdas, inespecíficas. Colelitiasis.